TOMOGRAFÍA COMPUTADA DE TÓRAX
DESCRIPCIÓN DE HALLAZGOS: Vía aérea central principal permeable. No identifico focos de condensación ni nódulos pulmonares sospechosos. Opacidad nodular sólida poligonal de 5 mm en lóbulo medio adosada a la cisura, con aspecto de un linfonodo intrapulmonar y un nódulo calcificado apical derecho, benigno. Pericardio fina, sin derrame. No se aprecia derrame pleural. Grandes vasos mediastínicos de calibre conservado. Placas ateromatosas calcificadas en aorta y troncos vasculares supraaórticos. Adenopatías en ligamento pulmonar paraaórticas bilaterales y retrocrurales que miden hasta 13 mm. Linfonodos axilares, hiliares y mediastínicos menores de 10mm. Esqueleto torácico sin lesiones agresivas evidentes. Aumento difuso de tamaño de la glándula tiroides.
IMPRESIÓN DIAGNÓSTICA: Ateromatosis aórtica y de troncos supraaórticos. Adenopatías en ligamento pulmonar para-aórticas y retrocrurales. Bocio.